HALLAZGOS: Adecuado contraste de la arteria pulmonar y sus ramas, no se observa defectos de llenado sugerentes de trombos. Tronco arterial pulmonar dilatado, mide 37 mm. Corazón con dilatación de las cámaras izquierdas. Leve aumento de grosor parietal del VD. Leve derrame pericárdico. Calcificaciones en arterias coronarias. Aorta torácica permeable, dilatada, con extensas placas de ateroma calcificadas y no calcificadas, varias de superficie ulcerada en aorta descendente. Dilatación aneurismática del arco aórtico hasta 44 mm. Dilatación de la aorta ascendente, de 43 mm y de la aorta supradiafragmática de 44 mm. Leve derrame pleural bilateral. No se observa adenopatías. Tiroides aumentada de tamaño. Vía aérea principal permeable. No se observa focos de condensación. Atelectasias bibasales. No se identifica nódulos de carácter sospechoso. Sin lesiones óseas de carácter agresivo. Acuñamiento de cuerpo vertebral T11. Cálculos calcificados en el lumen vesicular. Nódulos exofítico renales bilaterales hipodensos, de aspecto quístico.
IMPRESIÓN DIAGNÓSTICA: Sin evidencia tromboembolismo pulmonar. Signos de hipertensión pulmonar. Cardiomegalia, con dilatación de cavidades izquierdas e hipertrofia ventricular derecha. Leve derrame pericárdico y leve derrame pleural bilateral. Ateromatosis aortocoronaria, con dilatación aórtica difusa y aneurisma del arco aórtico. Bocio difuso. Colelitiasis.